TC de tórax
Descripción de hallazgos: Tráquea y bronquios principales permeables. No se observa focos de condensación. Focos parcheados de opacidad en vidrio esmerilado, presentes en todos los lóbulos pulmonares, de distribución peribroncovascular, predominando en el lóbulo inferior izquierdo. Algunos de estos focos se asocian a la presencia de imágenes quísticas de pared bien definida, la mayor en el segmento apicoposterior de LSI de 8 mm, sugerente de neumatoceles. No se observa nódulos pulmonares sospechosos. Pleura y pericardio normales. Corazón de tamaño normal. Grandes vasos mediastínicos de calibre y trayecto conservado. Linfonodos mediastínicos e hiliares menores a 10 mm en su eje corto. Esqueleto torácico sin lesiones infiltrativas ni traumáticas evidentes.
Impresión: Vidrio esmerilado bilateral según lo descrito, que impresiona de naturaleza inflamatoria - infecciosa, posiblemente germen oportunista (P. jirovecii).